Tomografía computada de tórax
Descripción de hallazgos: Árbol tráqueo bronquial principal permeable. Corazón de tamaño normal. No observo derrame pericárdico. Aorta y troncos supra aórticos principales de calibre conservado. Ateromatosis calcica de aorta. Linfonodos mediastinicos de tamaño normal Leve a moderado neumotórax derecho asociado a leve derrame pleural bi basal con atelectasias de ambos lóbulos inferiores. Leve cantidad de enfisema subcutáneo en hemitórax derecho. Disminución difusa de la densidad del parénquima hepático compatible con infiltración grasa. Cambios post quirúrgicos de esófago yeyuno anastomosis con tubo de drenaje con extremo distal en relación a ella. Imagen hipodensa cuneiforme a nivel del aspecto súpero medial del bazo, que no capta el medio de contraste. El examen en ventana ósea no evidencia hallazgos relevantes que consignar. Vía venosa yugular derecha con extremo distal en aurícula derecha. Sonda naso enteral con extremo distal en yeyuno. Tubo de drenaje ingresando por flanco derecho con extremo distal en lecho vesicular.
Impresión: Leve - moderado neumotórax a derecha. Derrame pleural bibasal. Atelectasias de ambos lóbulos inferiores. Leve enfisema subcutáneo en hemitórax derecho.